TC de tórax

Hallazgos:
Vía aérea principal permeable. No se observan focos de condensación ni derrame pleural. Atelectasias subsegmentarias en lóbulo medio y lóbulos inferiores. Pequeño nódulo pulmonar en el segmento ápico - posterior del lóbulo superior derecho de 3 mm (imagen 41). No se observan signos de enfermedad intersticial en el parénquima pulmonar. Grandes vasos mediastínicos de calibre conservado. Corazón de tamaño normal. Linfonodos mediastínicos menores de 10 mm. Linfonodo supraclavicular izquierdo de 12 mm. Nódulo exofítico renal derecho, hipodenso, de 18 mm, que puede corresponder a quiste. Pequeñas hernias diafragmáticas posteriores con contenido adiposo. Esqueleto torácico sin lesiones destructivas.

Impresión:
Adenopatía supraclavicular izquierda, inespecífica.